Tomografía computada de tórax

Hallazgos:
Examen: TOMOGRAFIA COMPUTADA DE TORAX HALLAZGOS: Árbol tráqueo-bronquial principal permeable. Estructuras vasculares mediastínicas sin alteraciones. No se observa linfonodos mediastínicos aumentados de tamaño. Los pequeños nódulos pulmonares bilaterales, no han experimentado cambios con respecto a TAC previo. Cámaras cardíacas de tamaño normal. Catéter de quimioterapia con su extremo distal en vena cava superior.

Impresión diagnóstica:
Control de nódulos pulmonares, estables en tamaño.